TC de tórax

Descripción de hallazgos:
Cambios post quirúrgicos caracterizados por resección esofágica, con interposición retroesternal de colon. No se observa colecciones mediastínicas. Vía aérea principal permeable. Bronquiectasia aislada en segmento anterior del lóbulo superior izquierdo. Ascenso del hemidiafragma izquierdo. No se observa imágenes de condensación. Pequeños nódulos pulmonares de 2 mm en lóbulo superior derecho (imagen 114) y de 4 y 2 mm en el segmento posterior del lóbulo inferior derecho (imagen 209 y 218 respectivamente). Nódulos calcificados, benignos (imagen 100 y 194). Leve enfisema paraseptal en lóbulo superior izquierdo. Leve derrame pleural izquierdo con atelectasias subsegmentarias posteriores del lóbulo inferior izquierdo. Leve engrosamiento septal liso en los lóbulos superiores, que puede traducir mínimo edema. Grandes vasos mediastínicos de calibre y trayecto normales. Escasas placas cálcicas en aorta y de vasos supraaórticos. Defecto de llene hipodenso en el segmento cervical de la vena yugular interna derecha, craneal al catéter de quimioterapia. Corazón de tamaño normal. Leve derrame pericárdico. No se observa linfonodos mediastínicos mayores de 10 mm. Esqueleto torácico sin lesiones destructivas evidentes. Secuelas de fracturas costales anteriores izquierdas. Pequeños nódulos tiroideos bilaterales. Reservorio de quimioterapia en región pectoral derecha con extremo distal en vena cava superior. Cambios de aspecto postquirúrgico en las partes blandas de la región cervical inferior izquierda.

Impresión:
Pequeños nódulos pulmonares de naturaleza indeterminada. Leve ateromatosis aórtica y de vasos supraaórticos. Leve derrame pleural izquierdo y leve derrame pericárdico. Pequeños nódulos tiroideos bilaterales. Signos de trombosis venosa profunda de aspecto reciente yugular interna izquierda. Leve enfisema pulmonar.